TC de tórax

Hallazgos:
El nódulo sólido de 8 mm en el segmento superior del lóbulo inferior izquierdo no presenta cambios. Nódulo calcificado de aspecto benigno en el lóbulo inferior derecho. Bronquiectasias cilíndricas y numerosos focos de impactación mucosa bronquial. Densidad lineal de aspecto cicatricial en el segmento superior del lóbulo inferior izquierdo. Aorta y tronco de la arteria pulmonar de calibre y trayecto normal. Corazón de tamaño normal. Leve derrame pericárdico. Calcificaciones en arterias coronarias. Ateromatosis cálcica aórtica y de vasos supraaórticos. Linfonodos mediastínicos e hiliares derechos calcificados. Nódulos tiroideos sin cambios.

Impresión:
Nódulo pulmonar estable en tamaño. Bocio multinodular. Patología de la vía aérea caracterizada por bronquiectasias cilíndricas e impactación mucosa bronquial.